Tomografía computada de tórax
Descripción de hallazgos: Árbol traqueo-bronquial principal permeable. Mínimo engrosamiento septal liso en lóbulos superiores. Atelectasia subsegmentaria lingular y en ambas bases pulmonares. No se identifican focos de condensación ni nódulos sospechosos. Superficies pleurales y pericardio sin alteraciones. Corazón de tamaño normal. Grandes vasos mediastínicos de trayecto y calibre normales. Mínima ateromatosis cálcica en el arco aórtico. Adenopatías retrocrural derecha, de hasta 8 mm, y subcarinal de 10 mm, inespecíficas. Esqueleto torácico sin lesiones traumáticas ni infiltrativas evidentes. Espondilosis dorsal. Aumento de tamaño difuso de la glándula tiroides, de estructura heterogénea y con extensión a la región torácica. Leve edema subcutáneo.
Impresión diagnóstica: Leve engrosamiento septal, probablemente secundario a edema intersticial. Adenopatías retrocrural y mediastínica, inespecíficas. Bocio intratorácico.